TC de tórax
Hallazgos: Traquea y bronquios permeables y de calibre normal. No se observan focos de condensación. Pequeño nódulo de 3 mm en el lóbulo inferior derecho. Superficies pleurales normales. Aorta de calibre normal con placas de ateroma calcificada. El tronco de la arteria pulmonar principal mide 37 mm. Corazón aumentado de tamaño. Placas de calcio en arterias coronarias. Linfonodo adyacente a la aorta ascendente, paratraqueales y periaórticos aumentados de tamaño, de 10 mm aproximadamente. Adenopatías cervicales inferiores, infraclaviculares izquierdas y axilares bilaterales, la mayor de ellas en la región axilar izquierda de 31 mm. Suturas metálicas esternales. Cambios degenerativos de columna dorsal. Leve derrame pleural derecho.
Impresión diagnóstica: Adenopatías axilares, cervicales inferiores e infraclaviculares izquierdas y mediastínicas que pueden estar en el contexto de un síndrome linfoproliferativo. Pequeño nódulo pulmonar derecho de naturaleza indeterminada. Leve derrame pleural derecho. Cardiomegalia. Signos de hipertensión pulmonar. Arterosclerosis aórtica y arterias coronarias.